Hallazgos: Árbol traqueo-bronquial principal permeable. En el tercio superior de la tráquea, en el aspecto posterolateral derecho se identifica un pequeño traqueocele. Atelectasias subsegmentarias en los segmentos superior y basal posterior del lóbulo inferior derecho y lingular superior. No se observa foco de condensación. Pequeños nódulos pulmonares completamente calcificados benignos en el segmento basal posterior derecho (219 y 231). No se observa nódulos sospechosos. Derrame pleural leve a izquierda. Pericardio sin alteraciones. Corazón de tamaño normal. Calcificaciones coronarias. Grandes vasos mediastínicos de trayecto y calibre conservados. No se observa linfonodos mediastínicos aumentado de tamaño. Fracturas costales izquierdas del 1ro al 9no arcos, del 2º al 7º en arcos anterior y posterior, de éstas, las de arcos anteriores están desplazadas y algunas cabalgadas, con desarrollo de puentes óseos entre los segmentos fracturados. Fractura no desplazada con signos de consolidación en evolución del tercer arco costal anterior derecho.
Impresión: Múltiples fracturas costales izquierdas, con características de tórax volante. Fractura no desplazada con signos de consolidación en evolución del tercer arco costal anterior derecho. Derrame pleural leve a izquierda. Ateromatosis coronaria.